Informe de TC de tórax
Descripción de hallazgos: Tráquea y bronquios principales permeables, de calibre conservado. Pulmones adecuadamente insuflados, sin imágenes de condensación. Fenómenos atelectásicos bibasales. Dos pequeños nódulos pulmonares sólidos, calcificados, menores a 3 mm en la periferia en lóbulo inferior izquierdo, benignos. Areas aisladas de enfisema paraseptal y centro-lobulillar en la periferia del segmento superior del lóbulo inferior derecho. No se observa derrame pleural. Corazón de tamaño normal. Pericardio sin alteraciones. Grandes vasos mediastínicos de calibre y trayecto conservado. Linfonodos periesófagicos y sub-aórticos prominentes de hasta 10 mm de diámetro menor. Adenopatías paracardiacas de hasta 7 mm. Esqueleto óseo torácico sin lesiones destructivas. Pequeña hernia hiatal.
Impresión: Adenopatías paracardiacas y periesofágicas.